Tomografía computada de tórax
Hallazgos: Arbol traqueobronquial principal permeable. No ha variado el engrosamiento focal de la pared traqueal distal descrito previamente. La opacidad irregular en el segmento anterior del LID descrita previamente, ha aumentado de tamaño y densidad (15 mm vs 13 mm) con discreta morfología nodular y zona de vidrio esmerilado en su interior con signo de “halo reverso”. Superficies pleurales y pericardio sin alteraciones. Corazón de tamaño normal. Grandes vasos mediastínicos de trayecto y calibre normales. No se observan linfonodos mediastínicos aumentados de tamaño. Esqueleto torácico sin lesiones traumáticas ni infiltrativas evidentes.
Impresión diagnóstica: Condensación en el lóbulo inferior derecho mayor tamaño en el estudio anterior. Engrosamiento de aspecto inflamatorio de la pared traqueal sin cambios. Ambos hallazgos son compatibles con una recidiva de su enfermedad.